Tomografía computada de tórax
Antecedentes: Hiperrreactividad bronquial.
Descripción de hallazgos: Tráquea y bronquios permeables, de calibre conservado. No se observan focos de condensación. Pequeñas opacidades lineales y nodulares mal delimitadas, periféricas en el tercio medio del pulmón derecho, inespecíficas. No observo hallazgos sugerentes de neumoconiosis. Superficies pleurales normales. Aorta torácica y arteria pulmonar de calibre conservado. Corazón de tamaño normal. Linfonodos hiliares t mediastínicos normales. Estructura ósea sin lesiones. Esteatosis hepática.
Impresión diagnóstica: Pequeñas opacidades periféricas en el tercio medio del pulmón derecho inespecíficas, posiblemente inflamatorias. No se observan otros hallazgos.